TC de tórax

Descripción de hallazgos:
Artefactos de movimiento respiratorio, que degradan la calidad de la imagen. Árbol traqueo-bronquial principal permeable. Pulmones hipoinsuflados, sin imágenes de condensación ni nódulos sospechosos. Existen escasas área parcheadas bilaterales en vidrio esmerilado que impresionan en contexto de hipoinsuflación. Mínimo derrame pleural izquierdo. Pericardio sin alteraciones. Corazón de tamaño normal. Ateromatosis calcificada coronaria. Calcificación parcial del anillo valvular aórtico. Grandes vasos mediastínicos de trayecto y calibre normales. Ateromatosis mixta de la aorta y los troncos supraaórticos. No se observan linfonodos mediastínicos mayores de 10 mm de diámetro menor. Esqueleto torácico sin lesiones traumáticas ni destructivas evidentes. Nódulo tiroideo derecho.

Impresión diagnóstica:
Ateromatosis calcificada aórtica, de troncos supraaórticos y coronaria. Mínimo derrame pleural izquierdo. Nódulo tiroideo derecho.